Tomografía computada de tórax
Hallazgos: Ascenso gástrico retroesternal. En el hemitórax izquierdo se ha instalado un drenaje pleural ubicado en la región posterior. Ha disminuido el neumotórax loculado visible en este lado. El derrame pleural ha disminuido levemente.. En el lado derecho persiste neumotórax y derrame pleural loculado de localización paravertebral, que ha disminuido levemente al comparar con estudio previo. A este lado hay una loculación que se ubica a la altura de la arteria pulmonar derecha. En el parénquima pulmonar persisten algunas opacidades reticulares en la língula, sin variaciones. No se han agregado focos de relleno alveolar. En el mediastino no se observan colecciones. Grandes vasos de configuración y calibre conservado. No se observan linfonodos aumentados de tamaño. Tiroides aumentada de tamaño y heterogénea.
Impresión: Derrame pleural bilateral, asociado a neumotórax loculado. Disminución del neumotórax y leve disminución del derrame pleural izquierdo en concordancia con la instalación de un tubo de drenaje.